Tomografía computada de tórax

Descripción de hallazgos:
Tráquea y bronquios principales. En el parénquima pulmonar se observa un patrón lineal reticular de predominio periférico y mayor en las regiones basales que se asocia a aumento de densidad en vidrio esmerilado, algunos focos de retículo intralobulillar y bronquiectasias por tracción, este último hallazgo visible en el lóbulo inferior izquierdo y la língula. No se observan areas de panalización. Hay algunos focos de aumento de densidad en vidrio esmerilado en los lóbulos superiores escasos, aislados. Imagen aérea quística de 11 mm en el lóbulo superior derecho y otra de 9 mm en el lóbulo inferior. Además se observan múltiples nódulos pulmonares, en ambos lados, en mayor numero a derecha, el mayor de los cuales mide 8 mm de diámetro y se encuentra adyacente al hilio pulmonar izquierdo en el segmento lateral. No se observan áreas de atrapamiento aéreo ni focos de condensación. En el mediastino los grandes vasos presentan configuración calibre normal. Ateromatosis aórtica. Corazón de tamaño conservado. Linfonodos mediastínicos calcificados. No se observan adenopatías hiliares o mediastínicas.

Impresión diagnóstica:
Hallazgos compatibles con enfermedad pulmonar intersticial difusa. Sus características no son típicas de Neumonia Intersticial Usual. Múltiples nódulos pulmonares bilaterales, en cuyo diagnóstico diferencial se debe considerar la posibilidad de implantes secundarios. Ateromatosis aórtica.